TC de tórax
Descripción de hallazgos: Examen técnicamente adecuado, con buena opacificación de la arteria pulmonar y sus ramas. No se observan defectos de llene en el árbol arterial pulmonar compatibles con trombos. Tronco de la arteria pulmonar de calibre normal, mide 25 mm de diámetro. Restantes vasos mediastínicos sin alteraciones. Aumento del tamaño cardíaco, con relación VD/VI < 1. No se observan linfonodos mediastínicos aumentados de tamaño. Superficies pleurales sin alteraciones. Escasa cantidad de líquido pericárdico. Foco de condensación en el segmento basal posterior del lóbulo inferior izquierdo. Esqueleto torácico sin lesiones.
Impresión diagnóstica: Examen sin evidencia de tromboembolismo pulmonar. Foco de condensación en el segmento basal posterior del lóbulo inferior izquierdo. Aumento del tamaño cardiaco.